Hallazgos: Vía aérea principal permeable. Leve engrosamiento difuso de la vía aérea periférica. No se observan focos de condensación. No se identifican nódulos pulmonares sospechosos. Mínimo enfisema paraseptal de lóbulo superior derecho, sin cambios. Sin derrame pleural. Grandes vasos mediastínicos de trayecto y calibre habitual. Placas hipodensas de ateroma en la aorta. Corazón de tamaño normal, sin derrame pericárdico. No se observan adenopatías mediastínicas. Nódulos hipodensos tiroideos bilaterales de 4 y 13 mm, sin cambios. Alambres de esternotomía continuos. Sin lesiones óseas de aspecto agresivo. Catéter venoso yugular derecho conectado a reservorio, con extremo distal en vena cava superior.
Impresión: Sin evidencia de diseminación secundaria de primario conocido. Mínimo enfisema paraseptal derecho. Nódulos tiroideos sin cambios. Ateromatosis aórtica.